Informe de TC de tórax
Descripción de hallazgos: Tráquea y bronquios permeables. Tubo traqueal bien situado. En el parénquima pulmonar se observan focos de relleno alveolar y en vidrio esmerilado difuso de distribución tanto central como periférica. Estas alteraciones no tienen predominio definido. Derrame pleural bilateral simétrico, leve a moderado. La aorta ascendente mide 37 mm y la aorta descendente 26 mm. El tronco de la arteria pulmonar principal mide 28 mm. Corazón de tamaño normal. Derrame pericárdico laminar. Linfonodos mediastínicos sin alteraciones. Vía venosa con extremo en la región discal de la vena cava superior.
Impresión diagnóstica: Focos de condensación pulmonar múltiple bilateral que pueden corresponder a un distress respiratorio, edema pulmonar o compromiso infeccioso. Derrame pleural bilateral. Leve derrame pericárdico.